HALLAZGOS: Adecuada opacificación del tronco pulmonar y sus ramas segmentarias con el medio de contraste. Tronco pulmonar permeable y de calibre conservado, sus ramas principales y segmentarias también se observan permeables, sin defectos de llenado sugerentes de trombosis. Corazón de tamaño normal, con adecuada relación VD/VI. Aorta permeable y calibre conservado. No se identifican adenopatías mediastínicAs, hiliares ni axilares. No se observa derrame pleural ni pericárdico. Tráquea y bronquios principales permeables. Focos parcheados de vidrio esmerilado en ambos lóbulos inferiores y superior derecho, de predominio periférico y posterior, asociado a bandas parenquimatosas y engrosamiento septal. No se observan focos de condensación ni nódulos. No se observan lesiones óseas traumáticas ni infiltrativas. Nódulo suprarrenal izquierdo de 19 mm de diámetro, con densidad adiposa, compatible con mielolipoma.
IMPRESIÓN: Examen sin evidencias actuales de tromboembolismo pulmonar. Neumonía multifocal, que podrían corresponder a infección por SARS-CoV 2. Nódulo suprarrenal izquierdo, compatible con mielolipoma.